Tomografía computada de tórax
Hallazgos: Vía aérea principal permeable con algunas impactaciones mucosas en los bronquios del segmento basal posterior del lóbulo inferior izquierdo. Bronquiectasias varicosas en los segmentos ápicoposterior y anterior del lóbulo superior izquierdo e impactaciones mucosas. Bandas de aspecto cicatricial en el lóbulo superior derecho y lóbulo medio. . Corazón de tamaño normal. Pericardio sin alteraciones. Grandes vasos mediastínicos de trayecto conservado. Aorta descendente con leve dilatación en su porción proximal. Placas de ateroma parcialmente calcificadas en aorta y troncos supra aórticas. Linfonodos mediastínicos de tamaño conservado. Esqueleto torácico sin lesiones traumáticas ni infiltrativas evidentes. Espondilosis cervicodorsal. Lesión focal hepática de aspecto quística. Dilatación del conducto de Wirsug sin causa evidente en este examen.
Impresión: Patologia de la via aérea caracterizada por escasas bronquiectasias varicosas e impactación mucosa bronquial. Lesiones de aspecto cicatricial bilaterales. Leve dilatación de la porción proximal de la aorta descendente. Ateromatosis aórtica y de vasos supra aórticos.